Descripción de hallazgos:
Árbol traqueobronquial principal y vasos mediastínicos de calibre y trayecto conservado. Pulmones adecuadamente insuflados, no se observan signos de neumotórax, derrame pleural ni condensación. Nódulo periférico de 3 mm. de diámetro en el segmento apical del lóbulo superior derecho, sin cambios respecto a examen previo. El nódulo periférico del segmento anterior del lóbulo superior izquierdo, ya no es visible. El nódulo de 4 mm de diámetro en el segmento basal antero medial del lóbulo inferior izquierdo y la tenue opacidad nodular de 5 mm de diámetro en el segmento basal lateral del lóbulo inferior izquierdo, no presentan cambios. Linfonodos mediastínicos paratraqueales, subcarinales y prevasculares, los paratraqueales derechos aumentados de tamaño el mayor de ellos de aproximadamente de 13 mm de diámetro, sin cambios. Corazón de tamaño normal, con algunas calcificaciones parietales aorticas.

Impresión:
Pequeños nódulos pulmonares bilaterales de naturaleza indeterminada, sin cambios, uno de ellos ya no es visible. Linfonodos mediastínicos aumentados de tamaño, sin cambios.